Informe de TC de tórax

Descripción de hallazgos:
Arbol traqueo-bronquial principal permeable. Se ha retirado tubo endotraqueal. Condensación y atelectasia de segmentos basales y parcialmente de segmentos superiores de ambos lóbulos inferiores. Banda atelectásica subsegmentaria de la língula. No se observa nódulos pulmonares de aspecto sospechoso. Derrame pleural bilateral mayor a derecha, de menor cuantía respecto a estudio previo. Pericardio sin alteraciones. El tronco de la arteria pulmonar mide 27 mm. Resto de grandes vasos mediastínicos de trayecto y calibre conservados. Se ha retirado catéter venoso central derecho. Trombo parcialmente oclusivo de la vena yugular interna derecha sin cambios. Se identifica una imagen nodular de 2 cm adyacente y en contacto con la vena yugular, predominantemente hipodensa con un centro de mayor densidad, parcialmente visible en los cortes más superiores. Se ha retirado sonda enteral. Linfonodos retrocrurales predominantemente periesofágicos ligeramente aumentados de tamaño, de hasta 7 mm. No se identifican otros linfonodos mediastínicos aumentados de tamaño. Adenopatía cervical inferior paratraqueal derecha de 10 mm. Resto sin cambios significativos.

Impresión:
Atelectasia parcial de ambos lóbulos inferiores. Leve a moderado derrame pleural bilateral mayor a derecha, de similar cuantía respecto a estudio previo. Trombosis yugular derecha. Formación nodular parcialmente visible, adyacente a la vena yugular interna y el músculo esternocleidomastoideo de naturaleza no precisada. Se sugiere evaluar con ecotomografía si clinicamente se justifica. Resto sin cambios significativos.